Descripción de hallazgos:
Se logra adecuado contraste a nivel de arteria pulmonar y ramas segmentarias. No se observan defectos de llene sugerentes de trombos. Arteria pulmonar a nivel de la bifurcación de calibre normal, mide 23 mm. Cámaras cardiacas de tamaño normal, sin desviación de septo y con relación VD/VI menor a 1. Árbol tráqueo-bronquial principal permeable. Pulmones bien insuflados, sin imágenes de condensación ni nódulos sospechosos. Leve enfisema paraseptal en los segmentos apicales y centrolobulillar aislado bilateral. Grandes vasos mediastínicos de trayecto y calibre normal. Moderado derrame pleural loculado derecho, de contornos convexos y compromiso cisural, asociado a una atelectasia pasiva parcial del lóbulo inferior derecho. Múltiples nódulos en el tejido adiposo subpleural de hasta 9 mm en el lóbulo inferior derecho. Adenopatías hiliares derechas, subcarinales, subaórtica, periesofágica y paracardiácas de hasta 11 mm. Esqueleto óseo sin lesiones de aspecto agresivas.

Impresión:
Examen negativo para tromboembolismo pulmonar. Derrame pleural derecho loculado. Adenopatías mediastínicas e hiliares derechas. Pequeños nódulos subpleurales derechos que pueden corresponder a adenopatías. Leve enfisema bilateral.